INFORME DE TC DE TÓRAX

HALLAZGOS:
Árbol traqueo-bronquial principal permeable. Tubo endotraqueal con 40 mm de la carina. Opacidades nodulares en vidrio esmerilado centrolobulillares en el segmento superior del lóbulo inferior derecho. Atelectasias subsegmentarias basal posterior y superior del lóbulo inferior izquierdo. No se identifica focos de condensación, derrame pleural ni neumotórax. Corazón de tamaño normal, sin derrame pericárdico. Grandes vasos mediastínicos de trayecto y calibre normales. Catéter venoso yugular derecho con extremo distal en vena cava superior. No se observan linfonodos mediastínicos ni axilares aumentados de tamaño. Sonda enteral con extremo distal infradiafragmático. Esqueleto torácico sin lesiones infiltrativas ni traumáticas.

IMPRESIÓN:
Opacidades centrolobulillares del lóbulo inferior derecho, que pudiesen tener un origen inflamatorio-infeccioso. Atelectasia subsegmentaria del lóbulo inferior izquierdo.